Tomografía computada de tórax
Hallazgos: Vía aérea principal permeable. Tráquea aumentada de calibre, mide hasta 29 mm de diámetro transverso, sin cambios. Parénquima pulmonar con extensa progresión del compromiso intersticial difuso en prácticamente todos los lóbulos, caracterizado por patrón reticular periférico bilateral, con gradiente ápico - basal, asociado a bronquiectasias por tracción y presencia de panalización. Áreas de vidrio esmerilado parchado en el segmento anterior del lóbulo superior derecho, en el lóbulo medio, y segmentos basales de lóbulo inferior derecho. No se observan focos de condensación ni nódulos pulmonares de carácter sospechoso. No se observa derrame pleural. Grandes vasos mediastínicos permeables y de calibre normal. Corazón de tamaño normal, no se observa derrame pericárdico. Múltiples linfonodos mediastínicos e hiliares, de hasta 15 mm. Dilatación del lumen esofágico. Sin lesiones óseas de carácter agresivo.
Impresión: Extensa progresión de enfermedad pulmonar difusa fibrosante conocida, compatible con patrón UIP. Aparición de áreas parcheadas de vidrio esmerilado en LM y LID, que pueden estar en contexto de sobre infección o exacerbación de patología de base. Traqueomegalia.